Hallazgos: Árbol traqueo-bronquial principal permeable. No se observa imágenes de condensación. Algunos nódulos menores de 5 mm, periféricos en los lóbulos superiores, posiblemente en vía aérea pequeña, con cambios. No se observa nódulos mayores de 5 mm. Mínimo enfisema paraseptal apical derecho, sin cambios. Cambios de aspecto cicatricial en las regiones mediales de los lóbulos inferiores. No se observa derrame pleural ni pericárdico. Corazón de tamaño normal. Ateromatosis coronaria. Grandes vasos mediastínicos de trayecto y calibre normal. Ateromatosis aortica. Leve dilatación de arteria bronquial desde el arco aórtico hacia el hilio pulmonar derecho, de 2,4 mm. No se observa linfonodos mediastínicos aumentados de tamaño. Estomago ascendido al hemitórax derecho posterior, con anastomosis esófago-gástrica, amplia, sin nódulos adyacentes. Esqueleto torácico sin lesiones destructivas evidentes. HALLAZGOS: Examen sin evidencia de diseminación intratorácica y sin variaciones significativas.